Hallazgos:
Árbol traqueo-bronquial principal permeable. Nódulo solido de 8 mm en el segmento basal anteromedial del LII (imagen 254). Su aspecto es sugerente de linfonodo intrapulmonar (periférico, ahusado, adosado a un vaso y comunicado a pleural con un septo interlobulillar). Superficies pleurales y pericardio sin alteraciones. Corazón de tamaño normal. Grandes vasos mediastínicos de trayecto y calibre normales. No se observan linfonodos mediastínicos ni axilares aumentados de tamaño. Esqueleto torácico sin lesiones infiltrativas ni traumáticas. Pequeñas hernias diafragmáticas posteriores con contenido adiposo, sin signos de complicación.

Impresión diagnóstica:
Nodulo solido del LII, probablemente linfonodo intrapulmonar.